HALLAZGOS: Tráquea y bronquios principales permeables. Bandas lineales basales bilaterales de aspecto atelectásico. En el parénquima persisten los nódulos visualizados en exámenes previos, todos de 4 mm o menos, que no presentan variaciones. Grandes vasos de configuración y calibre normal. Corazón de tamaño normal. En la región inferior del mediastino se observan adenopatías que eran visibles también en exámenes previos y una de ellas impresiona ser de mayor volumen pero de diámetro máximo sin variación. Con respecto a las adenopatías cervicales y supraclaviculares se observa un linfonodo que ha aumentado de tamaño que antes media 7 mm y actualmente mide 1,2 cm. También ha aumentado de tamaño una adenopatía adyacente a la clavícula que media 1,4 cm y actualmente mide 1,7. Una de las adenopatías visibles presenta calcificación parcial periférica en este estudio. No se observan lesiones óseas.
IMPRESIÓN: Nódulos pulmonares bilaterales sin cambios al comparar con estudios previos. Aumento de tamaño de adenopatías cervicales inferiores y supraclaviculares izquierdas.